HALLAZGOS: Examen técnicamente adecuado, con buena opacificación del tronco arterial pulmonar y sus ramas. No se identifica defectos de lleno luminales sugerentes de trombos en el árbol arterial pulmonar. El tronco de la arteria pulmonar mide 29 mm. Cardiomegalia global, con predominio de cámaras izquierdas. Disminución de calibre focal del tercio proximal de la vena subclavia derecha. Resto del grandes vasos mediastínicos de trayecto y calibre normales. Ateromatosis aórtica, coronaria y de vasos supraaórticos. Cambios de cirugía de revascularización miocárdica. Leve derrame pleural bilateral, algo mayor a derecha. No se observa linfonodos mediastínicos ni hiliares mayores de 10 mm. Linfonodos hiliares izquierdos calcificados. Atelectasia parcial del lóbulo inferior derecho. Áreas parcheadas de vidrio esmerilado en los lóbulos superiores. Mínimo engrosamiento de los septos interlobulillares asociado. No se observan nódulos pulmonares sospechosos. Leve enfisema pulmonar paraseptal. Aumento difuso de tamaño de la glándula tiroides, especialmente el lóbulo derecho, que se extiende al mediastino superior. Disminución de altura del cuerpo vertebral T9 asociado a acentuados cambios degenerativos de la columna dorsal. No se reconocen lesiones de aspecto agresivo ni traumáticas recientes. Alambres de esternotomía continuos. Dispositivo marcapasos subclavio izquierdo con electrodo con extremo distal de electrodos en orejuela derecha y transmural en el tercio apical ventrículo derecho, sin derrame pericárdico ni hematomas adyacentes. Aumento de densidad del hígado, es significativamente mayor que la densidad del bazo y del músculo estriado, alcanza 100 UH en la fase angiográfica pulmonar. Imágenes renales de aspecto quístico simple bilaterales Dilatación de la aorta abdominal infrarrenal, no caracterizable en este estudio. Pequeña hernia hiatal por deslizamiento.
IMPRESIÓN: Examen sin evidencia de tromboembolismo pulmonar. Vidrio esmerilado en lóbulos superiores, inespecífico, pudiera estar en contexto de resolución de edema pulmonar o traducir enfermedad pulmonar crónica. Leve derrame pleural bilateral y atelectasias bibasales. Cardiomegalia global. Ateromatosis aortocoronaria y de vasos supraaórticos. Bocio difuso endotorácico. Hiperdensidad del parénquima hepático, dados los antecedentes, es sugerente de depósito de Amiodarona.